Informe de TC de tórax
Hallazgos: Árbol traqueo-bronquial principal permeable. Imágenes cistoídeas paratraqueales posteriores derechas, que impresionan corresponder a traqueoceles. Parénquima pulmonar sin imágenes de condensación ni nódulos sospechosos. Pequeño nódulo calcificado milímetros adosado a la cisura menor. Pequeño quiste aéreo subpleural de 8 mm en el segmento basal lateral del LID, inespecífico. Superficie pleural y pericardio sin alteraciones. Corazón de tamaño normal. Grandes vasos mediastínicos de trayecto y calibre normales. No se observan linfonodos mediastínicos mayores de 10 mm. Esqueleto torácico sin lesiones óseas traumáticas ni destructivas evidentes. Pequeña hernia hiatal por deslizamiento.
Impresión diagnóstica: Estudio sin evidencias de diseminación torácica de primario conocido. Hernia hiatal.